TC DE TÓRAX

HALLAZGOS:
Fracturas de los arcos anteriores desde la primera a la sexta costilla izquierda, con desplazamiento y cabalgamiento de primera a cuarta costillas. Los arcos anteriores de la segunda a quinta costilla se observan fracturadas en dos o tres partes. Fractura conminuta del manubrio esternal, con hematoma retroesternal que se extiende hacia el cuello, a la región pretiroidea. Disminución de volumen pulmonar izquierdo, con algunas opacidades en relación a lóbulo superior izquierdo y língula. Banda atelectásica subsegmentaria basal en el lóbulo inferior derecho. Árbol tráqueo-bronquial principal permeable. Grandes vasos mediastínicos de trayecto y calibre normal. Placas ateromatosas en vasos supraaórticos y arco aórtico. Leve derrame pleural izquierdo. No se observa derrame pleural a derecha. No se observa neumotórax. No se observa linfonodos mediastínicos aumentados de tamaño. Corazón de tamaño normal. No se observa derrame pericárdico. Dilatación del esófago con hernia hiatal por deslizamiento. Marcapasos bicameral con electrodos en aurícula y ventrículo derechos.

IMPRESIÓN:
Fracturas de múltiples arcos costales izquierdos compatible con tórax volante. Fractura conminuta de manubrio esternal con hematoma subyacente que se extiende a la región pretiroidea. Disminución del volumen pulmonar izquierdo con algunos focos contusos. Leve derrame pleural izquierdo. Dilatación del esófago y hernia hiatal. Ateromatosis cálcica de vasos supraaórticos y arco aórtico.